Informe de TC de tórax

Hallazgos:
Examen técnicamente adecuado, con buena opacificación de la arteria pulmonar y sus ramas. No se observan defectos de llene en el árbol arterial pulmonar compatibles con trombos. Tronco de la arteria pulmonar de 27 mm de diámetro. Cámaras cardiacas de tamaño conservado, con relación VD/VI < 1. Grandes vasos mediastínicos sin alteraciones. Ateromatosis aórtica. Adenopatías prevasculares, paraaórticas, paratraqueales inferiores derechas e hiliares derechas de hasta 12 mm. Superficies pleurales y pericardio sin alteraciones. Árbol traqueo-bronquial principal permeable. Focos difusos de vidrio esmerilado y condensación de predominio subpleural y basal, con áreas de patrón en empedrado. En ambas bases se asocia a retículo, bronquiectasias y bronquiolectasias. Esqueleto torácico sin lesiones. Bocio intratorácico, asociado a nódulo hipodenso izquierdo de 29 mm.

Impresión:
Examen sin evidencias de tromboembolismo pulmonar. Hallazgos altamente sugerentes de neumonía COVID 19. Adenopatías mediastínicas e hiliares derechas, inespecíficas. Ateromatosis aórtica. Bocio intratorácico y nódulo izquierdo.